Informe de TC de tórax

Hallazgos:
Se obtiene adecuado contraste del tronco pulmonar el cual presenta un diámetro de hasta 18 mm., sin evidenciarse defectos de llene, ni tampoco en sus ramas principales, segmentarias ni subsegmentarias. Arbol tráqueo bronquial permeable. No se identifican focos de condensación parenquimatosa ni nódulos pulmonares. Fenómenos hipoventilatorios bibasales en las porciones dependientes. Bula de 10 mm. en el lóbulo pulmonar medio. Corazón de tamaño conservado. No se identifican linfonodos mediastínicos aumentados de tamaño. Aorta de trayecto y calibre habitual.